TC de tórax
Descripción de hallazgos: Tractos lineales de aspecto residual en el lóbulo superior izquierdo. Enfisema pulmonar de predominio centrolobulillar asociado a bulas. Las opacidades en vidrio esmerilado de distribución peribronquial han disminuido significativamente al comparar con estudio previo, algunas de ellas presentan franca regresión. El aumento de densidad en vidrio esmerilado visible en las regiones inferiores ha disminuido significativamente así como también el reticulado y algunas bronquiectasias por tracción que se visualizaban. No se observa aparición de otras lesiones. No hay focos de condensación. Superficies pleurales normales. En el mediastino los grandes vasos presentan configuración y calibre normal. Ateromatosis aórtica y de arterias coronarias. Corazón de tamaño conservado. Linfonodos mediastínicos aumentados de densidad.
Impresión: Control de enfermedad pulmonar secundario a amiodarona con disminución significativa de las alteraciones pulmonares visualizadas en estudio previo. Enfisema pulmonar.